Informe de TC de tórax

Hallazgos:
Árbol tráqueo-bronquial principal permeable. Grandes vasos mediastínicos de trayecto y calibre normales, con placas de ateroma calcificadas aorticas. Enfisema paraseptal y centrolobulillar bilateral, de predominio en lóbulos superiores. Opacidades pulmonares en vidrio esmerilado difusas bilaterales, asociadas a áreas reticulonodulares periféricas bilaterales y bronquiolectasias por tracción en los segmentos basales del lóbulo inferior derecho. No se observa panalización. Pequeños nódulos pulmonares derechos calcificados, benignos. Nódulo de 2 mm en segmento basal posterior del lóbulo inferior izquierdo. No se observa derrame pleural. No se observa linfonodos mediastínicos aumentados de tamaño. Corazón de tamaño normal. Imagen hipodensa renal derecha de 27 mm, de aspecto quístico. Colelitiasis.

Impresión:
Enfisema pulmonar. Signos de enfermedad pulmonar difusa con elementos de fibrosis sin características típicas de UIP. Entre los diagnósticos diferenciales a la UIP cabe mencionar una enfermedad intersticial relacionada al tabaco y una NSIP. Pequeño nódulo pulmonar izquierdo de naturaleza indeterminada. Ateromatosis cálcica aortica. Colelitiasis.